Informe de TC de tórax

Descripción de hallazgos:
Vía aérea principal permeable, con secreciones en la tráquea, bronquio fuente derecho y bronquio lobar inferior derecho. También hay algunas secreciones en bronquios segmentarios del lóbulo inferior izquierdo. Tubo traqueal con extremo distal a 54 mm de la carina. Atelectasia parcial del lóbulo inferior izquierdo. Leve derrame izquierdo. No se observa nódulos pulmonares sospechosos. Muy tenues densidades en vidrio esmerilado residuales en los lóbulos superiores. Trazas de enfisema centroacinar. Grandes vasos mediastínicos de calibre conservado. Corazón de tamaño normal, no se observa derrame pericárdico. Linfonodos mediastínicos normales. Catéteres centrales bilaterales con extremos en vena cava superior. Sonda enteral avanzada a abdomen.

Impresión:
Resolución casi completa del vidrio esmerilado bilateral. Atelectasia parcial del lóbulo inferior izquierdo. Leve derrame pleural izquierdo. Resto sin variaciones.